TC DE TÓRAX
DESCRIPCIÓN DE HALLAZGOS: Adecuada opacificación de la arteria pulmonar y sus ramas. Arteria pulmonar mide hasta 3,6 cm a nivel del tronco. No se observa defectos de llene sugerentes de trombos, considerando evaluación limitada de algunas ramas segmentarias. Relación VD/VI menor a 1. Corazón levemente aumentado de tamaño. Destaca aumento de tamaño de la aurícula izquierda. Aorta de calibre normal, permeable. Vasos supraaórticos sin alteraciones, de origen normal No se observa linfonodos mediastínicos aumentados de tamaño. Traquea y bronquios principales permeables. Marcado engrosamiento del intersticio axial y peribroncovascular, asociado a engrosamiento septal bilateral mas pronunciado hacia los lóbulos inferiores, asociado a algunas opacidades en vidrio esmerilado y moderado derrame pleural derecho.
IMPRESIÓN DIAGNÓSTICA: Los hallazgos descritos pueden estar en el contexto de un edema inrtersticial de probable origen cardiogénico.